Tomografía computada de tórax
Descripción de hallazgos: Vía aérea principal permeable. Focos de condensación parcheados que comprometen todos los lóbulos pulmonares, especialmente el pulmón derecho, asociados a focos de vidrio esmerilado con engrosamiento septal, que constituyen un patrón "en empedrado", estos focos tienen distribución peribroncovascular y periférica y, en algunas regiones, distribución perilobulillar. Leve derrame pleural bilateral mayor a derecha. Grandes vasos mediastínicos con dilatación del tronco de la arteria pulmonar, mide 32 mm y calcificaciones parietales aórticas y en troncos supraaórticos. Linfonodos mediastínicos paratraqueales superiores e inferiores bilaterales aumentados de tamaño hasta 13 mm. Corazón de tamaño aumentado. Calcificaciones coronarias. No se observa derrame pericárdico. Marcapasos en región pectoral izquierda, con extremos de electrodos en orejuela derecha (2) y ventrículo derecho, uno de los electrodos auriculares desconectado de la pila. Sin lesiones óseas de carácter agresivo.
Impresión: Hallazgos compatibles con neumonía multifocal. Derrame pleural bilateral mayor a derecha. Adenopatías mediastínicas. Ateromatosis aortocoronaria. Cardiomegalia. Dilatación de la arteria pulmonar.